TC de tórax

Hallazgos:
Examen técnicamente adecuado, con buena opacificación de la arteria pulmonar y sus ramas. No se observan defectos de llene en el árbol arterial pulmonar compatibles con trombos. Tronco de la arteria pulmonar de 20 mm de diámetro. Cámaras cardiacas de tamaño conservado, con relación VD/VI < 1. Grandes vasos mediastínicos sin alteraciones. No se observan linfonodos mediastínicos aumentados de tamaño. Superficies pleurales y pericardio sin alteraciones. Árbol traqueo-bronquial principal permeable. Pulmones adecuadamente insuflados, sin imágenes de condensación. Nódulo de 3 mm en el segmento posterior del LSD. Nódulo de 3 mm en el segmento anterior del LSD. Nódulo de 3 mm en el segmento superior del LII. Nódulo de 3 mm en el segmento anterior del LSI. Opacidades lineales irregulares basales bilaterales posiblemente por fenómenos hipoventilatorios. Esqueleto torácico sin lesiones traumáticas ni infiltrativas evidentes. Hemangioma en cuerpo vertebral de T7.

Impresión:
Examen sin evidencias de tromboembolismo pulmonar. Nódulos pulmonares de naturaleza indeterminada, sin cambios respecto a estudio previo.